TC de tórax

Hallazgos:
Examen limitado por artefacto de movimiento respiratorio. Tráquea y bronquios principales permeables, escasas secreciones adosadas a la bronquio izquierdo. Pulmones poco insuflados, no se demostró nódulos sospechosos o masas pulmonares. Mínimo derrame pleural izquierdo. Aorta torácica, calcificación y placas ateromatosas en el cayado, arteria pulmonar mide 30 mm que corresponde al límite superior de la normalidad. Calcificaciones coronarias moderadas, ateromatosas. Corazón de tamaño normal. No se demostró lesiones destructivas en el esqueleto torácico. Foco de enostosis a nivel del 5º cuerpo vertebral dorsal. Sonda enteral por esófago torácico con extremo distal a nivel gástrico.

Impresión:
Ateromatosis aortocoronaria. Arteria pulmonar de calibre límite, pudiera presentar hipertensión pulmonar.